Hallazgos: Árbol traqueo-bronquial principal permeable. Ha aparecido un nódulo pulmonar sólido de 7 mm en el segmento apicoposterior del lóbulo superior izquierdo (imagen 42). El nódulo pulmonar del mismo segmento mencionado en el estudio previo actualmente mide 2 mm (previo 5 mm, imagen 86). Nódulos pulmonares bilaterales calcificados menores de 3 mm, sin variaciones significativas. No se observa focos de condensación. No se observa derrame pleural. Superficies pleurales y pericardio sin alteraciones. Corazón de tamaño normal. Grandes vasos mediastínicos de trayecto y calibre normales, con pequeñas placas de ateroma calcificadas en arco aórtico y troncos supraaórticos. Ha aumentado de tamaño un linfonodo prevascular bajo derecho, ubicado por delante la desembocadura de la vena cava superior, mide 11 mm y medía 7 mm. Bocio difuso. No se observa lesiones óseas infiltrativas. Secuela de fractura del 10º arco costal posterior izquierdo.
Impresión: Aparición de nódulo pulmonar en lóbulo superior izquierdo y de adenopatía mediastínica derecha, hallazgo que puede estar en contexto de metástasis de primario conocido. Resto sin cambios significativos.